Tomografía computada de tórax
Hallazgos: Examen técnicamente adecuado con buena opacificación de la arteria pulmonar y sus ramas. Se observan múltilples defectos de llene endoluminales centrales que dilatan el vaso en relación a las ramas arteriales segmentarias para lóbulo superior derecho, lóbulo medio y para el lóbulo inferior ipsilateral También se identifican un defecto de llene endoluminal de similares características en relación arteria para lóbulo inferior izquierdo. Corazón de tamaño aumentado con relación VD/VI mayor a 1. Derrame pericárdico leve. Grandes vasos mediastínicos de trayecto y calibre conservados. Tronco de la arteria pulmonar mide 28 mm y la Aorta ascendente mide 33 mm. Placas ateromatosas en relación al cayado Aórtico, algunas de ellas calcificadas. Vasos supraaórticos impresionan elongados. Derrame pleural leve-moderado a izquierda Árbol bronquial principalmente permeable. Imágenes parcheadas en vidrio esmerilado en ambos campos pulmonares, compatibles con mosaico de perfusión. No se observan linfonodos mediastínicos aumentados de tamaño Se identifica gran hernia hiatal con parte del cuerpo gástrico en su interior y pequeña cantidad de líquido a nivel del saco herniario. Esqueleto torácico sin lesiones.
Impresión diagnóstica: Examen compatible con tromboembolismo pulmonar agudo con signos de sobrecarga de cavidades derechas. Derrame pleural izquierdo. Hernia hiatal según lo descrito. Ateromatosis Aórtica.